TC de tórax
Antecedentes clínicos: Tumor de sexta costilla izquierda.
Hallazgos: Tráquea y bronquios permeables. No se observan focos de condensación o nódulos mayores 3 mm. No se observa derrame pleural. Aorta torácica de trayecto y calibre normal. Aumento de calibre del tronco de la arteria pulmonar, mide 37 mm. Las arterias segmentarias se observan de calibre conservado. Corazón de tamaño normal. No se observan adenopatías hiliares o mediastínicas. Linfonodos cervicales inferiores y axilares normales. En el arco posterior de la sexta costilla izquierda se observa una lesión esclerótica levemente expansiva, de 18 mm de diámetro. Las partes blandas adyacentes se observan de características tomográficas conservadas. No se observan otras lesiones óseas.
Impresión: Lesión esclerótica levemente expansiva de la sexta costilla izquierda, de aspecto no agresivo. Aumento de calibre del tronco de la arteria pulmonar.